Hallazgos:
Se obtiene contraste adecuado de la arteria pulmonar y sus ramas. Tronco de la arteria pulmonar de calibre normal. No identifico defectos de llene sugerentes de trombo hasta ramas segmentarias. Derrame pleural bilateral laminar a izquierda y de leve a moderada cuantía a izquierda. Condensación casi completa del lóbulo inferior izquierdo, con broncograma aéreo. Bandas atelectásicas en el lóbulo inferior derecho. También se observan algunas bandas atelectásicas en el segmento lateral del lóbulo medio. Cámaras cardíacas de tamaño normal. Relación ventrículo derecho - ventrículo izquierdo menor a 1. Aorta torácica de calibre normal, con ateromatosis del arco a placas blandas. Moderada cantidad de ascitis.

Impresión:
Examen negativo para tromboembolismo pulmonar. Derrame bilateral, atelectasia de lobulos inferioreres y condensacion del LII. Ateromatosis aortica.